TOMOGRAFÍA COMPUTADA DE TÓRAX

DESCRIPCIÓN DE HALLAZGOS:
Vía aérea principal permeable. No se observa imágenes de condensación. Banda atelectásica en el segmento medial del lóbulo medio. Pequeño nódulo sólido de 3 mm (imagen 96) en el segmento apicoposterior. Superficies pleurales y pericardio sin alteraciones. Corazón de tamaño normal. Grandes vasos mediastínicos de trayecto y calibre normales. El tronco de la arteria pulmonar mide 21 mm. No se observan adenopatías. Esqueleto torácico sin lesiones infiltrativas ni traumáticas evidentes.

IMPRESIÓN DIAGNÓSTICA:
Examen sin hallazgos significativos.